Tomografía computada de tórax

Hallazgos:
Vía aérea principal permeable. Pequeños focos de relleno alveolar subpleurales en los segmentos anteriores de los lóbulos superiores. Mínimo enfisema pulmonar paraseptal. Opacidad nodular de 8 mm en el segmento basal posterior del lóbulo inferior izquierdo (imagen 234). Derrame pleural laminar bilateral. Grandes vasos mediastínicos permeables y de calibre normal. Corazón de tamaño normal, leve a moderado derrame pericárdico, con discreto realce de las hojas pericárdicas. Adenopatías cervicales inferiores izquierdas de hasta 24 mm, mediastínicas paratraqueales inferiores, subaórticas y subcarinales agrupadas, conformando un tejido mal delimitado que se extiende al hilio izquierdo y determina leve engrosamiento septal perhiliar; también se observa adenopatías paraaórticas y retrocrurales bilaterales. Catéter yugular derecho con extremo distal en vena cava superior. No se observa lesiones óseas infiltrativas o traumáticas.

Impresión diagnóstica:
Adenopatías cervicales inferiores izquierdas, mediastínicas bilaterales e hiliares izquierdas, posiblemente en contexto de proceso linfoproliferativo. Pequeños focos de relleno alveolar en lóbulos superiores, inespecíficos. Pequeño nódulo pulmonar del lóbulo inferior izquierdo de naturaleza indeterminada. Derrame pleural laminar bilateral y leve a moderado derrame pericárdico. Mínimo enfisema pulmonar.